Informe de TC de tórax
Hallazgos: Vía aérea principal permeable. No se observa imágenes de condensación. Algunos nódulos pulmonares bilaterales de hasta 4 mm., sin variaciones respecto a examen previo. Enfisema pulmonar paraseptal y centro lobulillar de predominio en los lóbulos superiores. No se observa derrame pleural ni neumotórax. Grandes vasos mediastínicos de trayecto y calibre normales, con algunas placas de ateroma parcialmente calcificadas parietales aórticas. Linfonodos mediastínicos de tamaño normal. Corazón de tamaño normal. Pequeños linfonodos periesofágicos de hasta 4 mm. Hernia diafragma posteriores bilaterales con contenido adiposo. Nódulo suprarrenal izquierdo de 20 mm. sin cambios de tamaño.
Impresión diagnóstica: Enfisema pulmonar. Nódulos pulmonares bilaterales de naturaleza indeterminada, estables en tamaño. Ateromatosis cálcica aórtica. Nódulo suprarrenal izquierdo estable en tamaño. Pequeños linfonodos periesofágicos.